Informe de TC de tórax
Descripción de hallazgos: Escasa burbujas de gas en la pared torácica anterior. Adenopatías no confluentes pre vasculares, de hasta 8 mm. Corazón y vasos mediastino de calibre normal, aorta torácica tortuosa al igual que los troncos supraaórticos. Tráquea, vía aérea central permeable, impactación mucosa en los bronquios para LII, atelectasia casi completa del pulmón izquierdo, en relación a derrame pleural, el cual presenta densidad levemente heterogénea, el pulmón derecho se presenta parcialmente insuflado, con atelectasia pasiva parcial del lóbulo inferior. Escasas burbujas de gas en la cavidad pleural derecha. Las imágenes de abdomen superior muestra contenido líquido y gas en el lecho vesicular, y un infarto esplénico anterior.
Impresión diagnóstica: Cambios postquirúrgicos de mediastino, con presencia de líquido y burbujas de gas en torno al asa ascendido, sin configura una colección delimitada. Derrame pleural bilateral mayor izquierda. Atelectasia prácticamente completa del pulmón izquierdo con impactación mucosa bronquial. Adenopatías mediastínicas.